DESCRIPCIÓN DE HALLAZGOS:
Árbol traqueo-bronquial principal permeable. Pulmones adecuadamente insuflados, sin imágenes de condensación. En el segmento basal posterior del lóbulo inferior derecho se identifica un nódulo sólido de 4 mm (imagen 186). En el segmento basal lateral del lóbulo inferior izquierdo, existe otro nódulo de similares características, de 4 mm (imagen 208). Superficies pleurales y pericardio sin alteraciones. Corazón de tamaño normal. Grandes vasos mediastínicos de trayecto y calibre normales. No se observa linfonodos mediastínicos aumentados de tamaño. Esqueleto torácico sin lesiones. En los cortes de abdomen se aprecia hígado de forma y tamaño normal, con disminución difusa de su densidad compatible con esteatosis.

IMPRESIÓN DIAGNÓSTICA:
Pequeños nódulos pulmonares bilaterales de naturaleza indeterminada.